TC de tórax
Hallazgos: Vía aérea principal permeable. Leve engrosamiento difuso las paredes bronquiales. No se observa focos de condensación. Nódulo pulmonar sólido en el segmento basal posterior del lóbulo inferior derecho, de 5 mm (imagen 243). Aisladas densidades centrolobulillares micronodulares en vidrio esmerilado periféricas en los lóbulos superiores, posiblemente bronquiolitis respiratoria en relación con hábito tabáquico. Sin derrame pleural ni pericárdico. Vasos mediastínicos de calibre normal, con algunas calcificaciones parietales de la aorta y origen de troncos supraaórticos. Placa hipodensa en el arco aórtico. Corazón de tamaño normal. No se observaron adenopatías. Sin lesiones óseas de carácter agresivo. Signos de gastrectomía parcial.
Impresión diagnóstica: Nódulo pulmonar basal derecho, de naturaleza indeterminada. Ateromatosis aórtica.